Tomografía computada de tórax
Antecedentes clínicos: Obs tromboembolismo pulmonar crónico.
Hallazgos: En el territorio vascular pulmonar no se observan defectos de llene que sugieran trombos. El tronco de la arteria pulmonar mide 22 mm. Corazón sin signos de sobrecarga derecha. No se observan trombos intracavitarios. Aorta de trayecto y calibre conservado. Tráquea y bronquios permeables. No se observan focos de condensación o nódulos mayores de 5 mm. Imagen quística en el lóbulo inferior izquierdo de 30 mm, lobulado, de pared fina, sin evidente comunicación con el árbol bronquial principal. No se observa derrame pleural. Linfonodos hiliares y mediastínicos de tamaño normal. Esófago de grosor conservado. Estructura ósea sin lesiones destructivas o infiltrativas.
Impresión diagnóstica: Examen sin hallazgos sugerentes de tromboembolismo pulmonar. Quiste pulmonar izquierdo.